HALLAZGOS: Árbol traqueobronquial permeable y sin lesiones. Pulmones adecuadamente insuflados. No se observan focos de condensación. Nódulos pulmonares bilaterales (al menos 11) de distintos tamaños, el mayor de ellos en el segmento basal anterior del lóbulo inferior derecho de 11 mm (imagen 201). No se observan focos de condensación. Opacidades hipoventilatorias posteriores bilaterales. No se observa derrame pleural ni neumotórax. Corazón de tamaño normal. Grandes vasos mediastínicos de calibre y aspecto normales. Calcificaciones parietales aórticas. Stent en arteria DA. Arteria circunfleja con algunas placas calcificadas en su porción proximal. No se observan linfonodos mediastinicos aumentados de tamaño. No se observan lesiones de es óseas destructivas o infiltrativas. Cambios degenerativos en columna dorsal.
IMPRESIÓN DIAGNÓSTICA: Nódulos pulmonares bilaterales de aspecto metastásico. Ateromatosis aortocoronaria.